DESCRIPCIÓN DE HALLAZGOS:
Vía aérea principal permeable. Moderado derrame pleural derecho y leve a izquierda. Catéter múltipropósito en la región posterior del espacio pleural derecho. Atelectasia parcial de los lóbulos inferiores, con broncolitos distales. No se identifica nódulos pulmonares sospechosos. Grandes vasos mediastínicos de calibre conservado. Extensas calcificaciones parietales aórticas. Corazón de tamaño normal. Leve derrame pericárdico. Calcificaciones en arterias coronarias. No se observa adenopatías mediastínicas. Sonda enteral avanzada a abdomen. Catéter central subclavio derecho con extremo distal en vena subclavia derecha. Esqueleto torácico sin lesiones infiltrativas.

IMPRESIÓN:
Moderado derrame pleural derecho y leve a izquierda. Ateromatosis aortocoronaria. Leve derrame pericárdico.